Informe de TC de tórax

Hallazgos:
Árbol traqueo-bronquial principal permeable. No se observa imágenes de condensación. Opacidades nodulares pericisurales, de morfología poligonal, a derecha de hasta 5 mm y a izquierda menores de 3 mm, que no han variado, compatibles con linfonodos intrapulmonares. No han aparecido otros nódulos pulmonares. Se ha resuelto el vidrio esmerilado bibasal. Persiste sin cambios el discreto engrosamiento pleural liso del aspecto posterior de los lóbulos inferiores. Corazón de tamaño normal. Pericardio sin alteraciones. Grandes vasos mediastínicos permeables, de calibre conservado. Reservorio de quimioterapia en región pectoral izquierda con extremo distal de catéter insinuado en vena cava superior. No se observa adenopatías mediastínicas, hiliares ni axilares según criterio de tamaño. Esqueleto torácico sin lesiones de aspecto agresivo. Glándula tiroides aumentada de tamaño y de aspecto heterogéneo, sin cambios.

Impresión:
Discreto engrosamiento pleural liso bibasal, inespecífico, sin cambios. Bocio difuso.